Tomografía computada de tórax

Descripción de hallazgos:
Se logra adecuado contraste a nivel de arteria pulmonar y ramas segmentarias. No se observan defectos de llene sugerentes de trombos. Arteria pulmonar a nivel de la bifurcación de calibre normal. Cámaras cardiacas de tamaño levemente aumentado, sin desviación de septo y con relación VD/VI menor a 1. Árbol tráqueo-bronquial principal permeable. Grandes vasos mediastínicos de trayecto y calibre normal. Calcificaciones parietales coronarias y de aorta y sus ramas principales. Pulmones bien insuflados, sin imágenes de condensación. Nódulos sólidos de 6mm en segmento anterior LSI (imagen 85) y de 7mm en segmento inferior lingula (imagen 156). Se observan 5 bulas en LSD y LII, la mayor de 11mm de diámetro. No se observa derrame pleural. Adenopatía subaórtica de 10mm.

Impresión diagnóstica:
Examen negativo para tromboembolismo pulmonar. Adenopatía mediastínica Nódulos sólidos de características indeterminadas